Tomografía computada de tórax

Hallazgos:
Significativo aumento de tamaño de las adenopatías mediastínicas y cervicales. La masa hiliar derecha que impresiona corresponder a conglomerado de adenopatías no presenta cambios significativos. Invade ramas de la arteria pulmonar para el lóbulo superior, las que presentan defectos de llene en su lumen y obstruye el bronquio lobar medio por compresión extrínseca. Ha aumentado de tamaño la condensación del lóbulo medio que posiblemente corresponde a fenómenos de neumonitis post obstructiva. Ha aparecido derrame pleural bilateral extenso, con atelectasia pasiva del parénquima adyacente de los lóbulos inferiores.. Nodulos pulmonares bilaterales sin cambios, salvo uno del lobulo inferior derecho que ha experimentado discreta disminución de tamaño.

Impresión diagnóstica:
Hallazgos compatibles con diseminación metastásica de acuerdo a lo descrito (adenopatias hiliares y mediastínicas, nodulos pulmonares, derrame pleural), .